TC de tórax
Antecedentes clínicos: Shock séptico de causa indeterminada.
Descripción de hallazgos: Tráquea y bronquios fuentes permeables. Ocupación completa por secreciones del los bronquios para los segmentos basales posteriores de los lóbulos inferiores y basal lateral del lóbulo inferior izquierdo. Engrosamiento difuso de las paredes bronquiales. Extensos focos de condensación que comprometen los segmentos anteriores de los lóbulos superiores, la língula y los segmentos basales posteriores y laterales de los lóbulos inferiores. Esto se acompaña de numerosos nódulos pulmonares centrolobulillares, la mayoría con distribución en "árbol en brote", especialmente rodeando los focos de condensación. Engrosamiento septal liso difuso bilateral. Derrame pleural laminar bilateral. Grandes vasos mediastínicos de calibre conservado. Corazón de tamaño normal. No se observa derrame pericárdico. Linfonodos mediastínicos de tamaño normal. Reservorio de quimioterapia en región pectoral derecha con extremo distal de catéter en vena cava superior. Catéter yugular derecho con extremo distal insinuado en aurícula derecha. Esqueleto torácico sin lesiones infiltrativas.
Impresión: Compromiso infeccioso pulmonar bilateral multifocal, según lo descrito, con signos de obstrucción bronquial segmentaria posiblemente por secreciones en los lóbulos inferiores. Engrosamiento septal bilateral, que puede traducir edema.